TC DE TÓRAX
HALLAZGOS: Arbol traqueobronquial principal de calibre normal y permeable. Pequeños focos de condensacion bilaterales de distribución periférica y peribroncovascular asociadas a opacidades perilobulillares y algunas opacidades en banda que se extienden hacia la pleura. También se observa escasas areas de atenuación en vidrio esmerilado. Escasas imágenes de bronquiolectasias por tracción en relación a algunos focos de condensación, lo que puede indicar algún grado de fibrosis. No se observa panalización. No hay derrame pleural ni neumotórax. Corazón de tamaño normal, con calcificaciones valvulares, sin derrame pericárdico. Grandes vasos del mediastino de calibre normal, observándose la aorta elongada, con calcificaciones parietales a nivel del arco y su porción descendente. Calcificaciones de las arterias coronarias. Múltiples linfonodos mediastínicos, el mayor de ellos subcarinal mide 10 mm. En los segmentos visibles se observa dos nódulos suprarrenales derechos de 10 y 12 mm con los caracteres de adenomas.
IMPRESIÓN: Hallazgos compatibles con neumonía organizada. Puede estar en el contexto de toxicidad por Nitrofurantoina. Ateromatosis aórtica y de las arterias coronarias. Calcificaciones valvulares aórticas, mitrales y tricuspideas. Adenomas suprarrenales derechos.